Tomografía computada de tórax
Hallazgos: Árbol traqueo-bronquial principal permeable. Pulmones adecuadamente insuflados, sin nódulos sospechosos. Opacidades en vidrio esmerilado bilaterales y periféricas de extensión limitada con predominio basal e izquierdo, pequeña condensación periférica en el lóbulo inferior izquierdo. Superficies pleurales y pericardio sin alteraciones. Corazón de tamaño normal. Grandes vasos mediastínicos de trayecto y calibre normales. No se observan linfonodos mediastínicos ni axilares aumentados de tamaño. Esqueleto torácico sin lesiones infiltrativas ni traumáticas evidentes. Cambios degenerativos de la columna dorsal.
Impresión diagnóstica: Opacidades en vidrio esmerilado periféricas, en el contexto son sugerentes de neumonía viral, el diagnóstico diferencial incluye neumonía organizada.